Informe de TC de tórax

Hallazgos:
Pulmones hipoinsuflados. Árbol traqueo-bronquial principal permeable. Condensación de lóbulo inferior derecho y en el lóbulo inferior izquierdo. Opacidades en vidrio esmerilado del lóbulo superior, medio derecho y lóbulos superior izquierdo. Derrame pleural leve - moderado derecho y mínimo izquierda. Pericardio sin alteraciones. Corazón de tamaño normal. Ateromatosis cálcica aortocoronaria Aorta torácica descendente y aumentado de calibre de aproximadamente 40 mm de diámetro. Resto de grandes vasos mediastínicos de calibre normales. No se observan linfonodos mediastínicos aumentados de tamaño. Esqueleto torácico sin lesiones traumáticas ni destructivas evidentes.

Impresión:
Hallazgos atípicos para neumonía por COVID-19. Neumonía multifocal basal bilateral con derrame pleural leve-moderado derecho y mínimo derrame pleural izquierdo. Signos de congestión pulmonar Ateromatosis aortocoronaria calcica.